Hallazgos:
Árbol tráqueo-bronquial principal permeable. Grandes vasos mediastínicos de trayecto y calibre normal. Enfermedad pulmonar difusa caracterizada por áreas de vidrio esmerilado, reticulo intralobulillar y algunas zonas con bronquiolectasias por traccion que indican desarrollo de fibrosis. No se observa panal. La distribución es predominantemente basal en el eje craneo caudal y sin claro predominio en el plano axial. No se observa derrame pleural. Se observa linfonodos mediastínicos de tamaño normal. Corazón de tamaño normal. Nodulo hipodenso de 18 mm en el istmo tiroideo. Se observa nódulo suprarrenal izquierdo, de aspecto inespecífico, de 1 cm.

Impresión diagnóstica:
Enfermedad pulmonar difusa, con escasos elementos de fibrosis, que puede corresponder a una UIP con patrón atípico o una NSIP fibrosa. Nodulo tiroideo. Nódulo suprarrenal izquierdo, de aspecto indeterminado.